Hallazgos: Traquea y bronquios principales permeables y de calibre normal. En el parénquima se observan signos de una enfermedad intersticial caracterizada por opacidades lineales periféricas, panalización y bronquiectasias por tracción que predominan en las regiones inferiores de ambos pulmones. No se observan focos de condensación ni nódulos centro lobulillares. En el lóbulo superior derecho se visualizan dos nódulos de 4 y 5 mm. de diámetro, no calcificados. Grandes vasos de configuración y calibre normal. Corazón de tamaño normal. No se observa linfonodos hiliares o mediastínicos aumentados de tamaño. Glándulas suprarrenales normales. En el parénquima hepático se observa una lesión focal hipodensa de 13 mm. de diámetro en el lóbulo derecho.
Impresión: Hallazgos compatibles con enfermedad pulmonar intersticial difusa asociado a colagenopatía. Pequeños nódulos pulmonares en el lóbulo superior derecho de aspecto tomográfico indeterminado. Lesión focal hepática que podría ser evaluado con Ecotomografía para definir si corresponde a un quiste o a una lesión sólida.